Informe de TC de tórax

Hallazgos:
Vía aérea principal permeable. No se observa imágenes de condensación. No se observa derrame pleural ni neumotórax. Grandes vasos mediastínicos de trayecto y calibre conservados. Como variante anatómica, la arteria vertebral izquierda se origina del arco aórtico. Corazón de tamaño normal. Calcificaciones en arterias coronarias. No se observa linfonodos mediastínicos ni hiliares mayores de 10 mm. Pequeñas imágenes osteoblásticas en cuerpos vertebrales L2 y L3. Reservorio de quimioterapia en pared torácica anterior izquierda, con catéter con extremo distal en vena cava superior.

Impresión:
Imágenes osteoblásticas vertebrales lumbares, inespecíficas.